TOMOGRAFÍA COMPUTADA DE TÓRAX
DESCRIPCIÓN DE HALLAZGOS: Examen técnicamente adecuado, con buena opacificación del tronco arteria pulmonar y sus ramas. No se identifican defectos de llene el árbol arterial pulmonar sugerentes de trombos. El tronco arteria pulmonar mide 28 mm. Corazón de tamaño normal, con relación VD / VI menor a 1. Grandes vasos mediastínicos de trayecto calibre normales. Leve derrame pleural bilateral. Pericardio fino. Aumento de la atenuación del tejido adiposo mediastínico, sin reconocer colecciones delimitadas. Tampoco se observan linfonodos mediastínicos ni hiliares aumentados de tamaño. Tráquea y bronquios principales permeables. No se observan focos de condensación pulmonar. Leve engrosamiento intersticial liso bilateral. Atelectasias de zonas dependientes. Trazas de enfisema centrolobulillar. No se observan lesiones óseas de aspecto agresivo. Sonda enteral de trayecto esofágico. Traqueostomía bien posicionada, con extremo distal a 29 mm de la carina. Cambios quirúrgicos cervicales de laringectomía total, con dos drenajes cervicales, un pequeño hematoma de 12 x 25 x 20 mm adyacente al lecho tiroideo derecho y presencia de enfisema subcutáneo y burbujas en los espacios profundos del cuello. Además se observa prótesis yugular derecha.
IMPRESIÓN: Examen negativo para tromboembolismo pulmonar. Signos de congestión pulmonar, leves. Leve derrame pleural bilateral.